Tomografía computada de tórax
Hallazgos: Árbol tráqueo-bronquial principal permeable. La adenopatia hiliar superior derecha, persiste del mismo tamaño que en examen previo. Se observa leve aumento de la impactación mucosa bronquial a distal. La adenopatia hiliar derecha inferior, sin cambios respecto a examen previo, sin alteraciones de la permeabilidad bronquial distal. Grandes vasos mediastínicos de trayecto y calibre normal. Pulmones bien insuflados, sin sombras de condensación ni nódulos. No se observa derrame pleural. No se observa linfonodos mediastínicos aumentados de tamaño. Corazón de tamaño normal.
Impresión diagnóstica: Control de ca de ovario, con adenopatías hiliares sin cambios respecto a examen previo y leve aumento de impactación mucosa bronquial superior.